TC DE TÓRAX

HALLAZGOS:
Examen técnicamente adecuado, con buena opacificación de la arteria pulmonar y sus ramas. No se observan defectos de llene en el árbol arterial pulmonar compatibles con trombos. Tronco de la arteria pulmonar de 30 mm de diámetro. Cámaras cardiacas de tamaño conservado, con relación VD/VI < 1. Grandes vasos mediastínicos sin alteraciones. Persisten los nódulos y masas pulmonares bilaterales, de distribución aleatoria, los no han variado significativamente de tamaño y en número de lesiones. En particular la del lóbulo inferior izquierdo (imagen 205) contacta el pericardio, sin descartar su invasión. No se observan focos de condensación. Persisten las adenopatías mediastínicas paratraqueales derechas, subcarinales e hiliares bilaterales, sin cambios significativos en su tamaño, la de mayor tamaño es subcarinal, la cual mide hasta 15 mm en su eje menor. Superficies pleurales y pericardio sin alteraciones. Árbol traqueo-bronquial principal permeable. En cortes cervicales se observa persistencia de la lesión osteolítica con componente de partes blandas que compromete escápula, acromion y cabeza humeral izquierda. En el presente control se observa una lesión ósea levemente expansiva en la escápula derecha.. Además de el conglomerado de adenopatías cervicales izquierdas. imagen sugerente de trombosis en la vena vertebral derecha. Reservorio de quimioterapia región pectoral izquierda, con extremo distal de su catéter en vena innominada. Circulación colateral por la pared torácica de la región escapular derecha, por lo que sugiere una estenosis subclavia.

IMPRESIÓN:
Examen sin evidencias de tromboembolismo pulmonar. Nódulos y masas pulmonares bilaterales compatibles con implantes secundarios, sin cambios significativos. Adenopatías mediastínicas e hiliares bilaterales. Persistencia de conglomerado de adenopatías cervicales, lesión osteolítica escapular y humeral izquierdas. Circulación colateral en la región escapular derecha.